TOMOGRAFÍA COMPUTADA DE TÓRAX

HALLAZGOS:
Árbol traqueo-bronquial principal permeable. Engrosamiento bronquial difuso, con mayor compromiso en lóbulos inferiores, asociado a impactación mucosa y leve atrapamiento aéreo, de similar cuantía. Bronquiectasias cilíndricas en lóbulo medio, língula y lóbulos inferiores, sin cambios Múltiples nódulos centrolobulillares, algunos con disposición en árbol en brote, de distribución azarosa en todos los lóbulos, con mayor compromiso de ambas bases pulmonares; donde confluyen y forman algunos focos más condensantes. Atelectasia crónica del segmento medial del lóbulo medio, sin cambios. No se observa derrame pleural. Corazón de tamaño normal. Pericardio fino. Grandes vasos mediastínicos de trayecto y calibre normales. Placas ateromatosas en cayado aórtico y aorta descendente. No se observan linfonodos mediastínicos mayores de 10 mm. Cambios degenerativos multisegmentarios de la columna dorsal.

IMPRESIÓN:
Extensa bronquiolitis infecciosa bilateral con compromiso algo mayor que en estudio previo. Bronquiectasias bilaterales. Resto del examen sin cambios significativos.